Informe de TC de tórax

Hallazgos:
Árbol traqueo-bronquial principal permeable. Pulmones sin imágenes de condensación nódulos sospechosos. Superficies pleurales y pericardio sin alteraciones. Corazón de tamaño normal. Aumento del diámetro del tronco de la arteria pulmonar, mide 32 mm, resto de los grandes vasos mediastínicos de trayecto y calibre normales. No se observa linfonodos mediastínicos mayores de 10 mm. Espondilosis dorsal y nódulos de Schmörl dorsales. Resto de esqueleto torácico sin lesiones traumáticas ni infiltrativas.

Impresión:
Aumento del diámetro del tronco de la arteria pulmonar, inespecífico.